INFORME DE TC DE TÓRAX
HALLAZGOS: En el mediastino anterior se observa una masa de aspecto neoplásico de 6.4 x 6 cm. en los diámetros transversal y antero-posterior respectivamente en el plano axial, lobulada, con dos prolongaciones nodulares hacia superior. Esta lesión rechaza las estructuras adyacentes y contacta con la porción ascendente de la aorta y con parte de la aurícula derecha, sin evidentes signos de invasión de estas estructuras. En el mediastino medio se observan linfonodos aumentados de tamaño, el mayor de ellos paratraqueal derecho de 21 mm. Grandes vasos mediastínicos de trayecto y calibre conservado. Arterioesclerosis aórtica. Corazón de tamaño normal. Leve derrame pericárdico. Tráquea y bronquios permeables, de calibre normal. Opacidades en vidrio esmerilado en el parénquima pulmonar principalmente en los lóbulos superiores, que puede estar en el contexto de una bronquiolitis respiratoria. Nódulo de 5 mm. en el segmento basal posterior del lóbulo inferior derecho y nódulo de 5 mm. en el segmento medial del lóbulo medio. Pequeño nódulo de 4 mm en el LSI. Opacidades lineales de aspecto residual en la língula. No se observa derrame ni engrosamientos pleurales. Lesiones óseas líticas y escleróticas en el esqueleto axial, la mayor de ellas de 16 mm. de diámetro, con aspecto de implantes secundarios. Litiasis renal izquierda, como hallazgo incidental con cálculos grandes, de hasta 18 mm. de diámetro. Quiste renal izquierdo.
IMPRESIÓN: Masa mediastínica anterior de aspecto neoplásico de probable origen tímico. Adenopatías mediastínicas. Lesiones óseas líticas compatibles con implantes secundarios. Nódulos pulmonares de naturaleza indeterminada. Leve derrame pericárdico. Litiasis renal izquierda.